TC de tórax

Hallazgos:
Examen técnicamente adecuado, con buena opacificación de la arteria pulmonar y sus ramas. No se observan defectos de llene en el árbol arterial pulmonar compatibles con trombos. Tronco de la arteria pulmonar de 29 mm de diámetro. Cámaras cardiacas de tamaño conservado, con relación VD/VI < 1. Grandes vasos mediastínicos de trayecto y calibre normales. Mínima ateromatosis cálcica aórtica. Adenopatía periaórtica de 12 mm y subcarinales de hasta 11 mm. Superficies pleurales y pericardio sin alteraciones. Árbol traqueo-bronquial principal permeable. Enfisema pulmonar centroacinar confluente, con mayor compromiso de ambos lóbulos superiores, mayor a derecha. Extensos focos de condensación y pequeños focos de vidrio esmerilado que comprometen todos los lóbulos pulmonares, con mayor compromiso de ambos lóbulos inferiores y con distribución predominantemente periférica. Esqueleto torácico sin lesiones de aspecto agresivo. Colecistolitiasis. Lesiones hipodensas corticales renales izquierdas de 20 y 13 mm.

Impresión diagnóstica:
Examen sin evidencias de tromboembolismo pulmonar. Hallazgos altamente sugerentes de neumonía por COVID 19. Enfisema pulmonar centroacinar confluente. Adenopatías mediastínicas, de aspecto reactivo. Colecistolitiasis.